Informe de TC de tórax

Hallazgos:
Árbol traqueobronquial principal permeable. Secreciones en el lumen de la tráquea. No se observan imágenes de condensación ni nódulos. Atelectasiasparcial crónica del lóbulo medio. Superficie pleural y pericárdica sin alteraciones. Corazón de tamaño normal. Grandes vasos mediastínicos de calibre trayecto normales. Falta de representación de la vena yugular interna derecha, sugerente de trombosis crónica, sin cambios. Persiste lesión quística de 19 mm en el espesor del mediastino anterior, sin cambios. No se observa adenopatías ni lesiones óseas infiltrativas. Ascenso diafragmático izquierdo.

Impresión diagnóstica:
Examen sin evidencia de diseminación. Resto sin cambios.